Informe de TC de tórax
Hallazgos: Árbol traqueobronquial principal permeable. Vasos mediastínicos de calibre conservado. Fina calcificación parietal en aorta ascendente. Pulmones sin presencia de focos de condensación. Tres nódulos pulmonares de hasta 3 mm (imágenes 43, 67 y 110). Nódulo de 4 mm paracisural derecho, que pudiera corresponder a linfonodo. No se observa derrame pleural. No se aprecian linfonodos mediastínicos mayores de 10 mm. Algunos linfonodos axilares bilaterales de hasta 12 mm, inespecíficos. Corazón de tamaño normal. Sin presencia de imágenes óseas traumáticas o destructivas en esqueleto torácico.
Impresión: Pequeños nódulos pulmonares bilaterales de naturaleza indeterminada.